HALLAZGOS: Árbol tráqueo-bronquial principal permeable. Grandes vasos mediastínicos de trayecto y calibre normal. Aumento de calibre del tronco de la arteria pulmonar, mide 34 mm Calcificaciones parietales en aorta ascendente y descendente. Se aprecian opacidades lineales bilaterales, de compromiso periférico y predominio basal asociado a imágenes de fibrosis con presencia de nódulos subpleurales calcificados, bronquiolectasias por tracción y escaso vidrio esmerilado. Este patrón ha aumentado levemente en relación a 2012. Nódulo pulmonar superior izquierdo de 8 mm, sin cambios. No se observa derrame pleural. No se observa linfonodos mediastínicos aumentados de tamaño. Corazón de tamaño normal.
IMPRESIÓN: Osificacion pulmonar subpleural difusa asociada a elementos de fibrosis, que ha aumentado levemente en relación a control de 2012. Nódulo pulmonar sin cambios. Aumento de calibre del tronco de la arteria pulmonar.